Hallazgos:
Severo artefacto de movimiento. Tráquea y bronquios fuentes permeables. Traqueostomía bien situada. Persiste extenso derrame pleural bilateral, algo mayor a derecha, sin variaciones significativas respecto a examen previo, asociado a atelectasia pasiva de los lóbulos inferiores y parte del lóbulo medio. No se observa neumotórax. Grandes vasos mediastínicos de calibre conservado. Disminución de calibre e hipodensidad de la vena yugular interna derecha. Cateter venoso yugular derecho con extremo insinuado en aurícula derecha. Corazón aumentado de tamaño. Prótesis valvular aórtica. Electrodos epipericárdicos. Linfonodos mediastínicos de tamaño normal. Suturas metálicas de esternotomía continuas.

Impresión diagnóstica:
Extenso derrame pleural bilateral asociado a atelectasia de lóbulos inferiores y lóbulo medio, sin cambios significativos respecto a examen previo. Cardiomegalia. Probable trombosis crónica de vena yugular interna derecha.